Hallazgos:
Vía aérea principal permeable. Tubo traqueal con extremo distal a aproximadamente 41 mm de la carina. Focos de condensación que comprometen gran parte de los lóbulos inferiores. Opacidades de relleno alveolar y en vidrio esmerilado de distribución en parche en los lóbulos superiores y lóbulo medio. Discreto engrosamiento septal bilateral, mayor en lóbulos superiores. Derrame pleural bilateral leve. No se observa neumotórax. Grandes vasos del mediastino de calibre conservado, con calcificaciones parietales aórticas. Corazón de tamaño normal. Calcificaciones coronarias. Linfonodos cervicales inferiores y mediastínicos aumentados de tamaño, hasta 13 mm a nivel paratraqueal inferior derecho. Tiroides aumentada de tamaño, con nódulos bilaterales calcificados, especialmente a izquierda. Catéter yugular derecho con extremo distal en vena cava superior. Sonda enteral avanzada a abdomen. Aumento difuso de la densidad del tejido adiposo subcutáneo del tórax, compatible con edema. Esqueleto torácico sin lesiones sustitutivas.

Impresión diagnóstica:
Compromiso alveolar multifocal que impresiona de origen inflamatorio - infeccioso. Derrame pleural bilateral leve. Linfonodos cervicales y mediastínicos levemente aumentados de tamaño. Ateromatosis aortocoronaria.